Tomografía computada de tórax
Hallazgos: Aorta torácica permeable y de calibre normal en todos los segmentos, sin flap de disección, hematoma intramural ni cambios inflamatorios perivasculares. Presenta placas de ateroma parcialmente calcificadas parietales, así como en los troncos supraaórticos. Orígenes de los troncos supraaórticos y arterias coronarias permeables y de configuración habitual. Tronco arterial pulmonar de calibre normal, sin trombos en sus ramas principales. Corazón de tamaño conservado, no se observa derrame pericárdico. No se observaron adenopatías ni derrame pleural. Vía aérea principal permeable. No se observa focos de condensación ni nódulos pulmonares de carácter sospechoso. Bandas atelectásicas del lóbulo medio, língula y lóbulo inferior izquierdo. Tenue patrón de atenuación en mosaico pulmonar bilateral, inespecífico. Pequeño foco esclerótico en el cuarto cuerpo vertebral dorsal, inespecífico.
Impresión: Ateromatosis aórtica.